Informe de TC de tórax

Hallazgos:
Vía aérea principal permeable. No se observa focos de condensación. Pequeño nódulo pulmonar de 4 mm en el segmento apicoposterior del lóbulo superior izquierdo (imagen 100). No se observa derrame pleural. Superficie pleural lisa. Grandes vasos mediastínicos permeables y de calibre conservado. Reservorio de quimioterapia subcutáneo pectoral derecho, con extremo distal de catéter insinuado en aurícula derecha. Corazón de tamaño normal, no se observa derrame pericárdico. No se identifica adenopatías. Esqueleto torácico sin lesiones infiltrativas.

Impresión:
Pequeño nódulo pulmonar del lóbulo superior izquierdo de naturaleza indeterminada.